Hallazgos: Árbol traqueo-bronquial principal permeable. Pulmones sin focos de condensación ni nódulos de aspecto sospechoso. Nódulo de forma triangular de 4mm en el lóbulo superior izquierdo (imagen 113, serie 1), con características de linfonodo pulmonar. Derrame pleural laminar derecho. Corazón de tamaño normal. Grandes vasos mediastínicos de calibre normal. No se observan linfonodos mediastínicos aumentados de tamaño. Esqueleto torácico sin lesiones de aspecto agresivo. Costilla cervical derecha, como variante anatómica. Dos nódulos mamarios derechos, descritos en ultrasonido previo.
Impresión: Derrame pleural laminar derecho.